Informe de TC de tórax

Descripción de hallazgos:
Árbol traqueo-bronquial principal permeable. Pulmones adecuadamente insuflados. No se observa focos de condensación. No se observa derrame pleural ni pericárdico. Corazón de tamaño normal. Grandes vasos supraaorticos de calibre y trayecto normal. No se observan linfonodos mediastínicos aumentados de tamaño. No se demostró lesiones óseas destructivas.

Impresión:
Sin evidencia de diseminación torácica.